Hallazgos: Tráquea presenta algunas secreciones en su tercio medio, así como en el bronquio fuente derecho. Engrosamiento parietal, leve dilatación y secreciones mucosas impactadas de bronquios segmentarios bibasales. Algunas imágenes nodulares en vidrio esmerilado y otras con relleno alveolar de distribución centrolobulillar y periféricas localizadas en los segmentos posterior del lóbulo superior derecho y basales posterior y lateral del lóbulo inferior derecho, sin variaciones significativas. No se observa nódulos sospechosos. Atelectasia parcial del lóbulo inferior izquierdo. Derrame pleural laminar a derecha y leve a izquierda, de menor cuantía respecto a estudio previo. No se observa engrosamiento ni captación patológica de la pleura izquierda. Corazón de tamaño normal. Grandes vasos mediastínicos de trayecto normal. Leve dilatación de aorta ascendente y descendente proximal. Varias linfoadenopatías paratraqueales inferiores bilaterales, subaórticas, subcarinales, paraesofágicas e hiliares bilaterales de hasta 17 mm, la mayoría calcificadas, sin cambios significativos respecto a estudio previo. Estructuras óseas sin lesiones infiltrativas. Pequeños nódulos tiroideos hipodensos.
Impresión diagnóstica: Disminución del derrame pleural izquierdo. Bronquiectasias y signos inflamatorios de la vía aérea pequeña. Linfoadenopatías mediastínicas e hiliares, descritas en examen previo, sin cambios.